TC de tórax
Hallazgos: Árbol traqueo-bronquial principal permeable. Pulmones adecuadamente hipoinsuflados, sin imágenes de condensación ni nódulos. No se observa derrame pleural ni neumotórax Corazón discretamente aumentada de tamaño de forma global. No se observa derrame pericárdico Grandes vasos mediastínicos de trayecto y calibre normales. Ateromatosis cálcica en la aorta y en las arterias coronarias.. Algunos linfonodos mediastínicos aumentados de tamaño, de hasta 10 mm paratraqueales bilaterales. Esqueleto torácico sin lesiones traumáticas ni infiltrativas evidentes. Cambios degenerativos en la columna de la columna.
Impresión: Cardiomegalia global. Ateromatosis cálcica aortocoronaria